Hallazgos: Arbol tráqueo bronquial principal permeable. Persiste sin cambios el tráqueocele en el tercio superior de la tráquea. Nódulo en el segmento ápico posterior del lóbulo superior izquierdo (imagen 39), sin cambios. No se observa nódulo en el lóbulo superior derecho descrito en examen previo. No se identifican otros nódulos mayores a 5 mm. No se observa un foco de condensación. Opacidades lineales de aspecto cicatricial bi-apicales. Superficies pleurales sin alteraciones. Corazón levemente aumentado de tamaño. Pericardio sin alteraciones. Grandes vasos mediastínicos de trayecto y calibre conservado. Placas de ateroma calcificadas en el arco aórtico y coronarias. No se identifican linfonodos mediastínicos aumentados de tamaño. Cambios degenerativos en la columna dorsal.
Impresión: Examen sin evidencias de diseminación intratorácica de primario conocido. Pequeño nódulo pulmonar izquierdo sin cambios.